Descripción de hallazgos: Examen técnicamente adecuado, con buena opacificación de la arteria pulmonar y sus ramas. No se observan defectos de llene en el árbol arterial pulmonar compatibles con trombos. Tronco de la arteria pulmonar de 22 mm de diámetro. Cámaras cardiacas de tamaño conservado, con relación VD/VI < 1. Pericardio sin alteraciones. Leve dilatación de la aorta ascendente y descendente que miden hasta 41 y 32 mm de diámetro respectivamente. Leve enfermedad ateromatosa aórtica y de vasos supraaórticos. No se observan linfonodos mediastínicos aumentados de tamaño. No se observa derrame pleural. Árbol traqueo-bronquial principal permeable. Pulmones adecuadamente insuflados, sin imágenes de condensación. Pequeño nódulo sólido de hasta 5 mm en el segmento basal posterior derecho, inespecífico (imagen 194). Pequeñas calcificaciones pleuro parenquimatosas en el segmento basal medial del lóbulo inferior derecho. Fracturas costales antiguas en los arcos costales anteriores de la cuarta, quinta y sexta costillas derechas.
Impresión: Examen sin evidencias de tromboembolismo pulmonar. Leve dilatación de la aorta ascendente y descendente. Ateromatosis aórtica de vasos supraaórticos. Pequeñas calcificaciones pleuroparenquimatosas en segmento basal medial derecho del LID. Nódulo sólido de hasta 5 mm en el segmento basal posterior del LID, inespecífico Fracturas costales antiguas derechas